Tomografía computada de tórax

Hallazgos:
Vía aérea principal permeable. Opacidades pulmonares en vidrio esmerilado bilaterales de distribución en parche, mayores en los lóbulos superiores, algunas confluentes. Enfisema paraseptal y centrolobulillar bilateral, mayor en lóbulos superiores. No se observa nódulos pulmonares sospechosos. No se observa derrame pleural. Grandes vasos mediastínicos de calibre y trayecto conservados. Reservorio en pared torácica anterior izquierda con catéter con extremo en vena cava superior. Corazón de tamaño normal. Calcificaciones en arterias coronarias. Linfonodos mediastínicos menores de 10 mm. Imagen focal renal derecha de baja densidad, posiblemente quiste, de 23 mm.

Impresión:
Opacidades en vidrio esmerilado pulmonares bilaterales compatibles con diagnóstico de referencia. Enfisema pulmonar. Ateromatosis coronaria.